TC DE TÓRAX

HALLAZGOS:
Árbol traqueo-bronquial principal permeable. Leve dilatación bronquial en ambos lóbulos inferiores. No se observan imágenes de condensación. Nódulo sólido de 4 mm en segmento superior del lóbulo inferior derecho, de morfología triangular y adosado a estructura vascular, con el aspecto de un linfonodo intrapulmonar (imagen 175). Pericardio sin alteraciones. No se observa derrame pleural. Corazón de tamaño normal. Grandes vasos mediastínicos de trayecto y calibre normales. Placas calcificadas aórticas. No se observan linfonodos mediastínicos aumentados de tamaño. Disminución de altura y hundimiento de la plataforma superior del cuerpo vertebral de T10.

IMPRESIÓN:
Leve ateromatosis aórtica. Hundimiento de la plataforma superior del cuerpo vertebral de T10 que dado antecedentes se sugiere controlar.